Informe de TC de tórax

Hallazgos:
Árbol tráqueo-bronquial principal permeable. Varias cicatrices parenquimatosas en pulmón derecho, con áreas de enfisema paracicatrizal, la lesión de mayor tamaño es apical. Se observa varios nódulos calcificados en pulmón derecho, el mayor de ellos de 4mm. Nódulo de 3 mm basal lateral, podría corresponder a impactación mucosa. Grandes vasos mediastínicos de trayecto y calibre normal. La aorta ascendente mide 32mm, la descendente mide 23mm. Tronco de arteria pulmonar mide 27mm. No se observa derrame pleural. Linfonodo paratraqueal alto derecho de 10 mm. Corazón de tamaño aumentado.

Impresión:
Nódulos pulmonares derechos sugerentes de granulomas. Adenopatía mediastínica, inespecifica.